DESCRIPCIÓN DE HALLAZGOS: Se logra adecuada opacificación de la arteria pulmonar y de sus ramas. Defectos de llene central y dilatación vascular, que comprometen ambas arterias pulmonares principales, con extensión hacia las bifurcaciones de arterias centrales lobares, segmentarias y algunas subsegmentarias de ambos campos pulmonares. Dilatación del tronco la arteria pulmonar, mide 37 mm. Dilatación cavidades cardíacas derechas, con inversión del septo interventricular Dilatación de arterias bronquiales, con origen en cayado y aorta descendente. Restantes grandes vasos mediastínicos de calibre conservado. Tráquea y bronquios principales permeables. Banda parenquimatosa periférica en segmento superior del lóbulo inferior derecho de morfología triangular y base pleural. Nódulos sólidos en segmentos basal posterior del lóbulo inferior derecho de 4 mm y otro de 3 mm en língula, inespecíficos. No se identifican adenopatías mediastínicas ni axilares. Cambios postquirúrgicos en cámara gástrica. Esqueleto torácico sin lesiones de aspecto destructivo ni infiltrativo evidentes. Hemangioma en cuerpo vertebral de T9.
IMPRESIÓN: Extenso tromboembolismo pulmonar central y segmentario bilateral de aspecto agudo, con signos de sobrecarga ventricular derecha. Dilatación de arterias bronquiales. La pequeña condensación en lóbulo inferior derecho puede corresponder a un infarto pulmonar o ser de origen atelectásico.